TC de tórax
Descripción de hallazgos: Tráquea y bronquios fuentes permeables. Algunos fenómenos de impactación mucosa en vía aérea distal. Opacidades nodulares en vidrio esmerilado peribroncovasculares en el lóbulo superior derecho. Nódulo sólido de 6 mm en segmento apical del lóbulo superior derecho. Nódulo sólido de 10 mm en segmento superior del lóbulo inferior derecho. Imágenes quísticas aisladas de 6 mm en el lóbulo medio. No se observa derrame pleural. Grandes vasos mediastínicos de calibre conservado, con algunas placas de ateroma parcialmente calcificadas parietales aórticas. Corazón de tamaño normal. Extensa calcificaciones en arterias coronarias. Leve cantidad de líquido pericárdico. Linfonodos periesofágicos y paracardíacos de hasta 8 mm. Dilatación del esófago, con contenido hipodenso y gas, posiblemente en contexto de enfermedad de base. Imagen focal hipodensa renal izquierda de 6 cm, posiblemente quística.
Impresión: Nódulos pulmonares derechos de naturaleza indeterminada. Opacidades en vidrio esmerilado pulmonares derechas, inespecíficas. Pudieran ser de origen inflamatorio. Ateromatosis cálcica aórtica y de arterias coronarias.